Descripción de hallazgos:
En el lóbulo inferior izquierdo aparecieron cinco nódulos, el mayor de ellos de aproximadamente 7 mm. en el segmento basal posterior. El nódulo pre-existente en el segmento basal antero-medial ha aumentado de tamaño, actualmente mide aproximadamente 6 mm. Además se observa la aparición de un pequeño nódulo de 3 mm. en el segmento superior del lóbulo inferior derecho , uno de 3 mm. de diámetro en el segmento lingular superior, y un nódulo de 6 mm. en el segmento anterior del lóbulo superior izquierdo. Pequeño nódulo periférico de 3 mm. de diámetro en el segmento anterior del lóbulo superior derecho ya presente en exámenes previos y sin cambios con respecto a este. En mediastino apareció una adenopatía para-esofágica inferior de aproximadamente 16 mm. de diámetro.

Impresión diagnóstica:
Nódulos pulmonares compatibles con metástasis. Adenopatía mediastínica paraesofágica